Informe de TC de tórax

Descripción de hallazgos:
Árbol tráqueo bronquial principal permeable. Múltiples masas pulmonares, bilaterales, de bordes lobulados y de forma irregular, la mayor de las cuales mide 53 mm de diámetro mayor, compatibles con diagnóstico de base, de similar tamaño. La masa del segmento superior del lóbulo inferior izquierda ya no se encuentra cavitada. Engrosamiento septal de tipo liso, bilateral, más evidente en regiones perihiliares. Ha aparecido un foco de relleno alveolar en el segmento posterior del lóbulo superior derecho, peribroncovascular y otros pequeños focos perihiliares bilaterales. Leve enfisema paraseptal, principalmente en región apical derecha. La masa mediastínica subcarinal mide 46 x 59 mm (previo 32 x 53 mm), con centro hipodenso, determina efecto de masa sobre estructuras vecinas y aparentemente invade el esófago en el tercio medio, a nivel subcarinal. Se observa además otras múltiples adenopatías mediastínicas e hiliares bilaterales, todas de mayor tamaño y determinan disminución de calibre del nacimiento de los bronquios segmentarios. También han aumentado de tamaño algunas adenopatías axilares derechas. Leve derrame pleural bilateral. Corazón de tamaño normal, la aurícula izquierda sin embargo, está comprimida por la masa adenopática subcarinal. No se observa trombos intracavitarios. Grandes vasos mediastínicos de calibre y trayecto conservados. Ocupación por contenido hipodenso de la vena yugular interna derecha, que se extiende hasta el lumen de la vena cava superior. Compromiso osteolítico del cuerpo vertebral de T8 a con extenso componente de partes blandas, que ha aumentado de tamaño respecto examen previo y que se extiende al canal raquídeo. La columna dorsal media presenta elementos de fijación. Reservorio quimioterapia en pared torácica derecha con extremo distal de catéter en vena cava superior. Resto sin variaciones significativas.

Impresión:
Significativo aumento del compromiso adenopático mediastínico, hiliar, cervical bilateral y axilar derecho, con signos de infiltración del esófago medio. Compromiso intersticial pulmonar bilateral, que puede corresponder linfangitis carcinomatosa o a edema. Leve derrame pleural bilateral. Signos de TVP yugular interna derecha, con extensión vena cava superior. Aumento de tamaño de la lesión osteolítica con componente de partes blandas de T8. Resto del estudio sin cambios significativos.